Descripción de hallazgos: Artefacto por movimiento respiratorio y adquisición marcadamente espirada, lo que disminuye la calidad de imagen. Tráquea y bronquios principales permeables, con algunas secreciones en el lumen de la tráquea y los bronquios fuentes. Múltiples focos de condensación y opacidades en vidrio esmerilado difusos de distribución parcheada bilateral, con distribución tanto peribroncovascular como periférica. Algunas de las condensaciones sigue un patrón de compromiso perilobulillar, se asocian a discreta dilatación de la vía aérea en el lóbulo medio, la língula y el lóbulo inferior derecho. Algunas bronquiolectasias por tracción apicales derechas de aspecto cicatricial, ¿cambios post actínicos?. Leve enfisema pulmonar centrolobulillar. Superficie pleural y pericárdica sin alteraciones. Corazón levemente aumentado de tamaño, con relación VD/VI mayor de 1. Leve dilatación del tronco arterioso pulmonar, mide 31 mm. Dilatación de la aorta ascendente, mide 41 mm. Ateromatosis calcificada aortica y de vasos supraaórticos. No se identifica linfonodos mediastínicos aumentados de tamaño. No se observan lesiones óseas de aspecto infiltrativo. Secuelas de fracturas costales izquierdas. Reservorio de quimioterapia en posición pectoral izquierda con extremo distal en cava superior.
Impresión diagnóstica: Compromiso alveolar focal bilateral, según lo descrito, entre los diagnósticos diferenciales considerar neumonía viral con elementos de neumonia en organización asociados. Dilatación de aorta ascendente. Algunos signos tomográficos de hipertensión pulmonar. Ateromatosis aortica y de vasos supraaórticos.